Hallazgos:
Adecuada opacificación de arterias pulmonares. No se identifican defectos intraluminles sugerentes de tromboembolismo pulmonar. Árbol tráqueo-bronquial principal permeable. Pulmones bien insuflados, sin sombras de condensación ni nódulos. No se observa derrame pleural. No se observa linfonodos mediastínicos aumentados de tamaño. Grandes vasos mediastínicos de trayecto y calibre normal. Tronco de arteria pulmonar dentro de limites normales Corazón de tamaño normal, con adecuada relación entre sus cámaras..

Impresión:
Examen sin hallazgos sugerentes de TEP